Tomografía computada de tórax
Hallazgos: Vía aérea principal permeable. No se observa imágenes de condensación. Persisten dos nódulos en vidrio esmerilado en el segmento lateral del lóbulo medio de 3 y 5 mm, sin cambios. Pequeño nódulo paracisural del lóbulo inferior derecho, de 2 mm, sin variaciones. No se observa derrame pleural ni neumotórax. Grandes vasos mediastínicos de trayecto y calibre conservados. Corazón de tamaño normal. Linfonodos mediastínicos de tamaño normal. Linfonodos hiliar derecho de 10 mm, sin cambios respecto a examen previo. Esófago distendido, con contenido líquido - aéreo.
Impresión diagnóstica: Nódulos pulmonares derechos, estables en tamaño.